Hallazgos: Aorta torácica de trayecto conservado. Hematoma intramural que compromete aorta ascendente, sin comprometer arco aórtico ni emergencia de los troncos supraaórticos. No se observan imágenes sugerentes de flap de disección o úlcera aórtica. Dilatación aneurismática de la aorta torácica a nivel sinusal 54 mm (54 mm) y de aorta descendente proximal 44 mm (43 mm). Placas de ateroma calcificadas en arco aórtico, aorta descendente y coronarias. En la aorta abdominal se observa pequeña formación sacular en relación a la emergencia del tronco celíaco por su borde izquierdo, de aproximadamente 15 mm de longitud, sin cambios. El tronco de la arteria pulmonar mide 29 mm. No se identifican imágenes endoluminales en el árbol arterial pulmonar compatibles con trombos. Corazón de tamaño normal. Leve derrame pericárdico. Árbol traqueo bronquial principal permeable. Pulmones hipoinsuflados. No se identifican focos de condensación ni nódulos sospechosos. No se observan linfonodos mediastínicos aumentados de tamaño.
Impresión: Hematoma intramural de la aorta ascendente. Se sugiere control precoz. Dilatación aneurismática de la aorta torácica a nivel sinusal y de aorta descendente proximal. Leve derrame pericárdico.